HALLAZGOS: Tráquea y bronquios permeables, de calibre conservado. Parénquima pulmonar sin focos de condensación. Pequeños nódulos pulmonares no mayores de 3 mm. Opacidad nodular en vidrio esmerilado de 6 mm en el lóbulo inferior derecho que no estaba presente previamente (imagen 106). Superficies pleurales normales, sin derrame. Grandes vasos del mediastino de trayecto y calibre normal. Corazón de tamaño normal. No se observan linfonodos hiliares o mediastínicos aumentados de tamaño. Pequeñas hernias de Bochdalek con contenido adiposo. No se identifican lesiones óseas destructivas o infiltrativas.
IMPRESIÓN: Opacidad nodular en vidrio esmerilado en el lóbulo inferior derecho, posiblemente de origen inflamatorio. Resto del estudio sin variaciones al comparar con estudio anterior.